Tomografía computada de tórax

Hallazgos:
Árbol traqueobronquial permeable. Pulmones adecuadamente insuflados, sin imágenes de condensación. No han aparecido nuevos nódulos sospechosos. Nódulos descritos previamente sin cambios. Superficies pleurales y pericardio sin alteraciones. Corazón de tamaño normal. Grandes vasos mediastínicos de calibre y trayecto conservado. No se observan linfonodos mediastínicos aumentados de tamaño. Reservorio de quimioterapia en tejido subcutáneo prepectoral derecha con extremo distal en vena cava superior. No se observan lesiones óseas destructivas en el esqueleto torácico.

Impresión:
Nódulos pulmonares bilaterales sin cambios.